TC DE TÓRAX

DESCRIPCIÓN DE HALLAZGOS:
Árbol traqueo-bronquial principal permeable, con leve engrosamiento parietal bronquial difuso asociado a tapones mucosos en ramas segmentarias basales de ambos lóbulos inferiores. Pulmones adecuadamente insuflados, sin imágenes de condensación ni nódulos sospechosos evidentes. Leve enfisema centroacinar bilateral. Bandas atelectásicas subsegmentarias bibasales. No se identifica derrame pleural ni neumotórax. Corazón de tamaño normal, sin derrame pericárdico. Calcificaciones coronarias y del plano valvular aórtico. Grandes vasos mediastínicos de trayecto y calibre normales. Calcificaciones parietales aórticas. No se observan linfonodos mediastínicos ni axilares aumentados de tamaño. Esqueleto torácico sin lesiones infiltrativas ni traumáticas. Hernia hiatal con ascenso del fondo gástrico, sin signos complicación.

IMPRESIÓN DIAGNÓSTICA:
Leve enfisema pulmonar bilateral. Tapones mucosos en ramas segmentarias basales de ambos lóbulos inferiores. Ateromatosis aorto-coronaria. Hernia hiatal no complicada.